Tomografía computada de tórax
Hallazgos: Árbol tráqueo-bronquial principal permeable. Grandes vasos mediastínicos de trayecto y calibre normal. Tronco de arteria pulmonar de calibre normal, mide 29mm. Pulmones bien insuflados, sin imágenes de condensación. Nódulo de 2mm, en el segmento superior del LID, sin cambios. Nódulos pulmonares del segmento basal lateral del LID, que impresionan de menor tamaño respecto a examen previo. No se observa derrame pleural. No se observa linfonodos mediastínicos aumentados de tamaño. Corazón de tamaño normal.
Impresión diagnóstica: Control de tu. Testicular. Pequeños nódulos pulmonares estables en tamaño hace mas de dos años.